Tomografía computada de tórax

Hallazgos:
Árbol tráqueo-bronquial principal permeable. Grandes vasos mediastínicos de trayecto y calibre normales. Condensaciones de los segmentos basales del lóbulo inferior derecho y del lóbulo inferior izquierdo de aspecto atelectásico. Opacidad en vidrio esmerilado en el vértice del pulmón derecho. Moderado derrame pleural bilateral. No se observa linfonodos mediastínicos aumentados de tamaño. Corazón de tamaño normal. Catéter venoso yugular derecho con extremo en vena cava superior. Nódulo sólido mamario izquierdo de 8 mm.

Impresión:
Moderado derrame pleural bilateral asociado a condensaciones atelectásicas bibasales. Opacidad en vidrio esmerilado pulmonar derecha, inespecifica. Nódulo mamario izquierdo.